Hallazgos:
Arbol traqueobronquial permeable. Se observan opacidades lineales mal definidas y en vidrio esmerilado asociado a bronquiolectasias /bronquiectasias por tracción y reticulado intralobulillar, de distribución preferente periférica con gradiente céfalocaudal; que no han variado respecto a examen precedente. Elemento lineal denso sugerente de sutura tipo stappler en LID. Enfisema leve, estable. Nódulo de 4 mm calcificado en segmento lingular superior. No se observa derrame pleural o neumotorax. No se visualizan adenopatías mediastínicas Corazón de tamaño normal. Aorta con calcificaciones parietales No se observan lesiones óseas traumáticas o destructivas en esqueleto toráxico.

Impresión:
Enfermedad pulmonar difusa con elementos de fibrosis, morfológicamente estable.